Tomografía computada de tórax

Hallazgos:
Cánula de traqueostomía bien posicionada. Vía aérea central permeable. Atelectasia pasiva del lóbulo inferior derecho, y parcial del lóbulo inferior izquierdo sin cambios. No observo opacidades pulmonares nuevas. Significativa elevación de hemidiafragma derecho, sin cambios. Significativa hipertrofia de arterias bronquiales. Ateromatosis cálcica de la aorta torácica. Bocio endotorácico nodular con nódulo dominante en lóbulo tiroideo izquierdo que mide 4 cm, sin cambios. Sonda enteral por esófago torácico con extremo distal a nivel gástrico. No hay derrame pleural ni derrame pericárdico. Fracturas costales múltiples consolidadas. Fracturas flexo compresivas no recientes dorsal y lumbar (T5 - L1).

Impresión diagnóstica:
Persiste atelectasia pasiva completa del lóbulo inferior derecho y parcial del lóbulo inferior izquierdo, no hay nuevas opacidades pulmonares. Resto estudio sin cambios significativos con respecto al previo.